HALLAZGOS: Vía aérea principal permeable. Leve engrosamiento bronquial difuso. Pulmones sin focos de condensación. Nódulo sólido de 4 mm en segmento basal posterior del lóbulo inferior izquierdo inespecífico (imagen de 241) Opacidades nodulares poligonales y adosadas a las cisuras de hasta de 7 mm, con aspecto de linfonodos intrapulmonares. Trazas de enfisema centrolobulillar. Superficies pleurales y pericardio sin alteraciones. Grandes vasos mediastínicos de calibre conservado. Ateromatosis calcificada aórtica, de troncos supra aórticos y de arterias coronarias. Corazón de tamaño normal. No se observan linfonodos aumentados de tamaño. Lesión ósea mixta predominantemente esclerótica, levemente expansiva y con un área de densidad adiposa en su interior en el cuarto arco costal anterior izquierdo. Foco de enostosis en el sexto arco costal posterior derecho. Dilatación pielocalicial del riñón izquierdo y divertículos colónicos.
IMPRESIÓN DIAGNÓSTICA: Estudio sin evidencia de bronquiectasias. Nódulo pulmonar izquierdo, inespecífico. Trazas de enfisema pulmonar. Ateromatosis aórtica, coronaria y de vasos supraaórticos. Lesión ósea mixta costal izquierda, indeterminada.